Tomografía computada de tórax
Hallazgos: Árbol tráqueo-bronquial principal permeable. Tubo endotraqueal a 18 mm de la carina. Grandes vasos mediastínicos de trayecto y calibre normal. Cateter de swan-ganz avanzado hasta arteria interlobar derecha proximal. Catéter venoso yugular derecho cuyo extremo distal se ubica en tronco braquicefalico derecho y catéter yugular izquierdo, cuyo extremo distal se ubica en vena cava superior. Pulmones con múltiples focos de condensación centrales peribroncovaculares. Atelectasias de segmentos basales posteriores de aspecto pasivo. Derrame pleural bilateral moderado, mayor a derecha. No se observa linfonodos mediastínicos aumentados de tamaño. Corazón de tamaño normal. Esófago con sonda enteral avanzada hacia abdomen.
Impresión diagnóstica: Condensaciones bilaterales múltiples. Dentro del diagnóstico diferencial considerar neumonia, hemorragia alveolar y edema no cardiogénico.